TC DE TÓRAX

HALLAZGOS:
Vía aérea principal permeable. No se observa focos de condensación. Nódulo calcificado de 3 mm en el segmento posterior del lóbulo superior derecho (imagen 106), sin cambios. No han aparecido otros nódulos. Grandes vasos mediastínicos permeables y de calibre normal. Corazón de tamaño conservado, no se observa derrame pericárdico. Superficie pleural lisa, sin derrame. No se observa adenopatías. Reservorio de quimioterapia en tejido adiposo subcutáneo pectoral derecho, con extremo distal de catéter en vena cava superior. No se observa lesiones óseas infiltrativas.

IMPRESIÓN:
Pequeño nódulo calcificado en lóbulo superior derecho, sin cambios.